Tomografía computada de tórax
Hallazgos: Árbol traqueo-bronquial principal permeable. Ascenso del hemitórax derecho. Pulmones sin imágenes de condensación ni nódulos sospechosoS. Múltiples microcalcificaciones en los lóbulos inferiores siguiendo el intersticio perilobulillar y peribroncovascular, sin cambios. Atelectasia subsegmentaria basal derecha y engrosamiento pleural ipsilateral de aspecto residual. Banda atelectásica en lóbulo inferior izquierdo. Leve derrame pleural derecho. Corazón de tamaño normal. No se observa derrame pericárdico. No se observan adenopatías mediastínicas. Persiste el engrosamiento parietal del ángulo hepático del colon, sin identificarse plano de clivaje entre este y la superficie diafragmática derecha, identificándose edema subcutáneo en el antiguo trayecto del tubo de drenaje, también en contigüidad a este último. No se identifican colecciones evidentes. Secuelas de fracturas costales izquierdas.
Impresión diagnóstica: Engrosamiento parietal del ángulo hepático del colon, que se encuentra en directa relación con la superficie diafragmática y el antiguo trayecto de drenaje pleural. Leve derrame pleural derecho. Resto del estudio sin hallazgos de relevancia para consignar.